Hallazgos:
Artefacto de movimiento. Adecuado contraste de la arteria pulmonar y ramas principales. No se observa defecto de llene sugerentes de trombos. El tronco de la arteria pulmonar mide aproximadamente 22 mm. Corazón de tamaño normal, con una relación ventrículo derecho - ventrículo izquierdo menor a 1. Aorta permeable y de calibre conservado. No se observa linfonodos mediastínicos mayores de 10 mm. Vía aérea principal permeable con leve engrosamiento de las paredes bronquiales. No se observa imágenes de condensación ni neumotórax. Atelectasia subsegmentaria del lóbulo inferior izquierdo. Nódulo pulmonar de 4 mm en base izquierda. Vesícula biliar moderadamente distendida, con leve engrosamiento parietal y líquido perivesicular.

Impresión:
Examen sin evidencias de tromboembolismo pulmonar. Los hallazgos descritos a nivel vesicular pudieran estar en el contexto de colecistitis aguda, a confirmar con ultrasonido. Nódulo pulmonar indeterminado.